TC de tórax

Hallazgos:
Reservorio de quimioterapia en región pectoral derecha, con extremo distal en aurícula derecha. Árbol tráqueo-bronquial principal permeable. Grandes vasos mediastínicos de trayecto y calibre normal. Aorta ascendente mide 32 mm, descendente mide 21 mm y tronco de arteria pulmonar mide 22 mm. Leve ateromatosis cálcica aortica y coronaria. Pulmones bien insuflados, sin imágenes de condensación. Pequeño nódulo calcificado en segmento superior del LII, benigno. Discreto enfisema sin cambios. No se observa derrame pleural ni neumotórax Las adenopatías axilares, hiliares y mediastínicas previamente descritas, actualmente miden menos de 10 mm. Un linfonodo subcarinal que media 9 mm actualmente mide 5 mm. No se observa adenopatías mayores a 10 mm. Corazón de tamaño normal. No se observa derrame pericárdico.

Impresión:
Disminución de tamaño de las adenopatías mediastínicas según lo descrito. Resto del examen sin cambios significativos.